Informe de TC de tórax

Descripción de hallazgos:
Examen técnicamente adecuado, con buena opacificación del tronco de la arteria pulmonar y sus ramas. Defecto de llene excéntrico de la rama arterial para segmento basal anteromedial del lóbulo inferior izquierdo, observando menor calibre, sin variaciones. El tronco de la arteria pulmonar mide 24 mm. Corazón de tamaño normal con hipertrofia concéntrica del VI y relación VD / VI menor a 1. Grandes vasos mediastínicos de trayecto calibre normales. Ateromatosis aórtica. Leve derrame pleural bilateral, mayor derecha. No se observa linfonodos mediastínicos aumentados de tamaño. Tráquea y bronquios principales permeables. No se observan focos de condensación pulmonar. Similar tamaño del nódulo del segmento anterior del lóbulo superior derecho con aspecto de linfonodo (imagen 185). Enfisema centrolobulillar y leve paraseptal. No han aparecido lesiones óseas traumáticas ni de aspecto agresivo. Incidentalmente se observa neumoperitoneo, que puede estar en contexto postquirúrgico. Nódulos tiroideos, sin cambios.

Impresión diagnóstica:
Examen sin evidencia de tromboembolismo pulmonar de aspecto reciente. Tromboembolismo pulmonar crónico de la arteria segmentaria del lóbulo inferior izquierdo. Leve derrame pleural bilateral. Neumoperitoneo. Resto sin variaciones de relevancia que consignar.